TC DE TÓRAX

HALLAZGOS:
Vía aérea central permeable. No se observa focos de condensación ni nódulos sospechosos. Nódulo sólido de 3 mm en el segmento apical del lóbulo superior derecho (imagen 70), que no ha variado desde 2014. Superficies pleurales sin alteraciones. Corazón de tamaño normal. No se observa derrame pericárdico. Grandes vasos mediastínicos de trayecto y calibre normales. No se observa adenopatías mediastínicas, hiliares ni axilares. Tiroides de tamaño normal, con nódulos hipodensos bilaterales de hasta 6 mm. Reservorio de quimioterapia en el espesor del tejido celular subcutáneo en la región pectoral derecha, con extremo distal en vena cava superior. No se observa lesiones óseas infiltrativas.

IMPRESIÓN:
Sin evidencia diseminación torácica. Nódulos tiroideos.